DESCRIPCIÓN DE HALLAZGOS: Tráquea y bronquios principales permeables. Grandes vasos mediastínicos de trayecto y calibre normal. Pulmones sin imágenes de condensación ni nódulos sospechosos. Nódulo pericisural derecho con aspecto de linfonodo intrapulmonar descrito previamente, sin cambios (imagen 152). No se observa derrame pleural. No se observa linfonodos mediastínicos aumentados de tamaño. Corazón de tamaño normal. Aumento difuso de tamaño de glándula tiroides, sin cambios. Esqueleto torácico sin lesiones destructivas.
IMPRESIÓN DIAGNÓSTICA: Examen sin evidencias de diseminación secundaria. Bocio leve.